TC de tórax
Antecedentes clínicos: Neoplasia de recto. Recaída ganglionar retroperitoneal. Comparación: Tomografía del 13 de agosto de 1018.
Hallazgos: Tráquea y bronquios permeables, de calibre normal. Parénquima: Pequeños nódulos de hasta 4 mm, sin cambios. No han aparecido otros nódulos. Enfisema pulmonar sin variaciones. Cambios cicatriciales superiores izquierdos. Pleura normal. Aorta torácica y arteria pulmonar sin variaciones. Vía venosa en vena cava superior. Corazón de tamaño normal. Linfonodos hiliares y mediastínicos normales. Esófago normal. Estructura ósea: leves cambios degenerativos de columna dorsal. Pared torácica sin hallazgos. Pequeño nódulo tiroideo izquierdo sin cambios.
Impresión: Pequeños nódulos pulmonares estables. Resto del estudio también sin variaciones.